TC de tórax
Hallazgos: Grandes vasos mediastínicos de calibre conservado. Escasas imágenes de enfisema centrolobulillar. Atelectasia cicatricial del lóbulo medio, con bronquiectasias agrupadas. Bandas atelectásicas cicatriciales en los segmentos anteriores de ambos lóbulos superiores, língula, segmento basal medial del lóbulo inferior derecho y en ambas bases. Bronquiectasias en relación a las atelectasias cicatriciales y en lóbulo inferior derecho. Pequeños nódulos centrolobulillares aislados en ambos lóbulos superiores, de aspecto inespecífico. No se observa derrame pleural. No se observan adenopatías mediastínicas. Corazón de tamaño aumentado. Calcificaciones en la pared aórtica, velos valvulares y arterias coronarias.
Impresión: Enfisema leve. Atelectasia cicatricial del lóbulo medio y subsegmentarias en las localizaciones descritas. Cardiomegalia. Ateromatosis calcificada aórtica y de arterias coronarias.